TOMOGRAFÍA COMPUTADA DE TÓRAX

DESCRIPCIÓN DE HALLAZGOS:
Árbol traqueo-bronquial principal permeable. Se identifican multiples opacidades parenquimatosas sugerentes de focos de relleno alveolar, de patrón parcheado asociados a áreas en vidrio esmerilado y algunos nódulos centrolobulillares, visibles en todos los segmentos pulmones, con predominancia en ambas bases pulmonares las que se encuentran extensamente comprometidas, mayormente a derecha. Corazón de tamaño normal. Grandes vasos mediastínicos de trayecto y calibre normales. Adenopatias en ventana aorto pulmonar y para aórticas izquierdas de hasta 12 mm. de diámetro menor.

IMPRESIÓN:
Los hallazgos descritos en relación al parénquima pulmonar pueden estar en el contexto de una hemorragia alveolar. Correlacionar con antecedentes clínicos. Adenopatias mediastínicas.